TC DE TÓRAX
HALLAZGOS: Traquea y bronquios principales permeables. Opacidades reticulares periféricas bilaterales, predominantemente en las bases pulmonares, asociada a algunas bronquioelectasias por tracción. No se identifican condensación ni nódulos pulmonares. No se aprecia derrame pleural. Se identifica una calcificación focal pleural póstero - inferior derecha de 6 mm. Corazón de tamaño normal. Pericardio sin alteraciones. Linfonodos hiliares aumentados de tamaño, miden hasta 10 mm en eje menor. Tiroides de tamaño normal, con un nódulo hipodenso de 11 mm en el lóbulo izquierdo. Esqueleto óseo sin lesiones destructivas.
IMPRESIÓN: Hallazgos compatibles con enfermedad pulmonar difusa con elementos de fibrosis, con un patrón de posible UIP. Adenopatías hiliares. Nódulo tiroideo izquierdo.